HALLAZGOS:
Artefacto por movimiento que degrada la calidad de la imagen. Árbol tráqueo-bronquial principal permeable. Disminución de volumen con opacidades irregulares, algunas calcificaciones asociado a bronquiectasias por tracción en el segmento anterior del lóbulo superior derecho, de aspecto cicatricial. Fibrosis periosteofitaria en lóbulo inferior derecho. Banda gruesa cicatricial en lóbulo superior izquierdo. En el segmento basal lateral del lóbulo inferior derecho se observa un nódulo solido lobulado de 5 mm. No se observa otros nódulos mayores a 4 mm. Ni imágenes de condensación. No se observa derrame pleural. Corazón de tamaño normal. Calcificaciones coronarias y en válvula aórtica. Grandes vasos mediastínicos de trayecto y calibre normal. Aorta con calcificaciones parietales No se observa linfonodos mediastínicos aumentados de tamaño. Espondilosis y cambios degenerativos multisegmentarios. Diafragmas discontinuos en las regiones posteriores, con leve ascenso de tejido adiposo y polos renales superiores en segmento posterior bilateral.

IMPRESIÓN DIAGNÓSTICA:
Pequeñas hernias de Bochdalek. Nódulo pulmonar en el lóbulo inferior derecho de naturaleza indeterminada. Se sugiere control en plazo no mayor de seis meses. Atelectasia cicatricial con bronquiectasias en el LSD y banda cicatricial en el lóbulo superior izquierdo. Ateromatosis aortica, coronaria y calcificación del anillo aortico.